Informe de TC de tórax
Hallazgos: Vía aérea central permeable. No se identifica imágenes de condensación. No se observa nódulos sospechosos. Atelectasia subsegmentaria lingular. Trazas de enfisema centroacinar. Grandes vasos mediastínicos de calibre y trayecto conservados. Ateromatosis calcificada del arco aórtico y vasos supraaórticos. Corazón de tamaño normal. Ateromatosis calcificada de vasos coronarios. No se identifica derrame pleural ni pericárdico. No se observan adenopatías. Esqueleto sin lesiones infiltrativas. Lesión focal esclerótica en el cuerpo vertebral de T8 de 9 mm, de aspecto no agresivo, compatible con foco de enostosis. Leve acuñamiento anterior de los cuerpos vertebrales de T7 y T8. Fracturas antiguas del 6° al 8º arcos costales derechos. Nódulo tiroideo izquierdo de 5 mm. Pequeña hernia hiatal. Leve cantidad de líquido peritoneal.
Impresión diagnóstica: Sin evidencia de diseminación torácica. Ateromatosis calcificada aórtica y de vasos coronarios. Leve acuñamiento anterior de los cuerpos vertebrales de T7 y T8. Hernia hiatal.